Descripción de hallazgos:
Árbol tráqueo-bronquial principal permeable. Pulmones bien insuflados, sin imágenes de condensación ni nódulos. Grandes vasos mediastínicos de trayecto y calibre normal. Dilatación de ambas arterias bronquiales No se observa derrame pleural. No se observa linfonodos mediastínicos aumentados de tamaño. Corazón de tamaño normal.

Impresión:
Dilatación de arterias bronquiales, inespecifica.